Tomografía computada de tórax

Descripción de hallazgos:
Árbol tráqueo-bronquial principal permeable. Tubo endotraqueal ubicado a 22 mm de la carina, en situación baja. Significativa resolución de la mayoría de las extensas condensaciones bilaterales de distribución difusa, persistiendo en su lugar algunas áreas de opacidad en vidrio esmerilado y escasas condensaciones en el aspecto posterior de ambos lóbulos inferiores. Leve derrame pleural bilateral, mayor a derecha. Pericardio sin derrame. Grandes vasos mediastínicos de trayecto y calibre normal. Corazón de tamaño normal. Algunos burbujas aéreas en aurícula derecha, posiblemente en contexto de cateterización. No se observa linfonodos mediastínicos aumentados de tamaño. Ya no se observa neumomediastino, significativo. Esqueleto torácico sin lesiones agresivas. Catéter venoso central derecho en confluencia yugulo - subclavia derecha y catéter venoso izquierdo con extremo distal en aurícula derecha. Sonda enteral cursando por esófago, con extremo distal infradiafragmático. Resto estudio sin nuevos hallazgos.

Impresión:
Resolución significativa de las condensaciones difusas bilaterales. Leve derrame pleural bilateral. Tubo endotraqueal en situación baja.